Hallazgos:
Se logra adecuado contraste a nivel de arteria pulmonar y ramas segmentarias. No se observan defectos de llene sugerentes de trombos. Arteria pulmonar a nivel de la bifurcación de calibre normal. Cámaras cardiacas de tamaño normal, sin desviación de septo y con relación VD/VI menor a 1. No se observa derrame pericárdico. Grandes vasos mediastínicos de trayecto y calibre normal. Placas ateromatosas calcificadas aorto coronarias y de vasos supra aórticos. Árbol tráqueo-bronquial principal permeable. Ha disminuido el engrosamiento septal y las opacidades parcheadas en vidrio esmerilado en lóbulos superiores sugerentes de congestión pulmonar. Atelectasias pasivas bibasales. Leve derrame pleural bilateral. Linfonodos mediastínicos paratraqueales izquierdos de hasta 9 mm, sin cambios. Nódulo tiroídeo izquierdo sin cambios. Secuela de fractura costal del arco posterior de la quinta costilla derecha. Costilla cervical derecha. Sonda enteral con extremo distal al antro gástrico. Vesícula distendida de pared difusamente engrosada asociado a aumento de la atenución del tejido adiposo adyacente de aspecto edematoso, con cálculos en su interior. Lesión focal hepática compatible con absceso sin cambios.

Impresión:
Examen negativo para tromboembolismo pulmonar. Algunos signos de edema pulmonar, de menor cuantía que en examen previo. Leve derrame pleural bilateral. Colelitiasis asociado a engrosamiento parietal y edema perivesicular sin cambios que impresiona estar en el contexto de proceso inflamatorio pancreático. Resto del examen sin cambios significativos que consignar.